HALLAZGOS:
Árbol tráqueo-bronquial principal permeable. No se observa focos de condensación ni nódulos pulmonares mayores a 4 mm. Superficies pleurales y pericardio sin alteraciones. Corazón de tamaño normal. Grandes vasos mediastínicos de calibre y trayecto habitual. No se observa linfonodos hiliares ni mediastínicos mayores a 10 mm. Tejido tímico en mediastino anterior. No se visualiza la glándula tiroides. Leve aumento de densidad de las partes blandas cervicales anteriores, posiblemente cambios postquirúrgicos. Algunos linfonodos adyacentes al lecho tiroideo de hasta 7 mm, inespecíficos. Esqueleto torácico sin lesiones destructivas. Tejido con densidad partes blandas por sobre el plano muscular paravertebral en la región dorsolumbar izquierda, con algunas calcificaciones, inespecífico.

IMPRESIÓN:
Examen sin evidencias de diseminación torácica de primario conocido.